Tomografía computada de tórax
Hallazgos: Árbol tráqueo-bronquial principal permeable. Traque mide hasta 30 mm de diámetro anteroposterior. Grandes vasos mediastínicos de trayecto y calibre normal. Pulmones bien insuflados, sin imágenes de condensación ni nódulos. No se observa derrame pleural. No se observa linfonodos mediastínicos aumentados de tamaño. Corazón de tamaño normal. Calcificaciones parietales de arterias coronarias.
Impresión: Ateromatosis calcica coronaria.